INFORME DE TC DE TÓRAX
HALLAZGOS: Tráquea y bronquios principales permeables. Engrosamiento parietal de los bronquios segmentarios y subsegmentarios del lóbulo medio, con abundantes tapones mucosos. Además se observan nódulos centrolobulillares, la mayoría de atenuación en vidrio esmerilado y otros de mayor densidad. Algunos presentan morfología de “árbol en brote”. Foco de de condensación con disminución de volumen en el segmento medial del LM. Quiste pulmonar de 6 mm en el segmento anterior del LID. No se observan nódulos de aspecto sospechoso. Superficies pleurales y pericardio sin alteraciones. Corazón de tamaño normal. Grandes vasos mediastínicos de calibre conservado. No se observan linfonodos mediastínicos aumentados de tamaño. Esqueleto torácico sin lesiones de aspecto agresivo. Nódulo tiroideo derecho hipodenso de 6 mm.
IMPRESIÓN: Foco de condensación y signos de bronquiolitis infecciosa en el lóbulo medio. Pequeño nódulo tiroideo derecho.